TC DE TÓRAX

HALLAZGOS:
Árbol traqueobronquial principal permeable. Pulmones adecuadamente insuflados, sin imágenes de condensación ni nódulos de aspecto sospechoso. Se observan tres nódulos poligonales de hasta 5 mm, sugerentes de linfonodos en lóbulos superior y medio derechos (imágenes 111,164, 279) y algunos nódulos pericisurales (imágenes 177, 244 y 278) de hasta 4 mm, también con aspecto de linfonodos intrapulmonares. Escasas atelectasias lineales bibasales. Superficies pleurales y pericardio sin alteraciones. Corazón de tamaño normal. Grandes vasos mediastínicos de calibre normal. No se observan linfonodos mediastínicos aumentados de tamaño. Esqueleto torácico sin lesiones de aspecto agresivo.

IMPRESIÓN:
Examen sin evidencias de neumonía.